TC DE TÓRAX

HALLAZGOS:
Árbol tráqueo-bronquial principal permeable. No se observan focos de condensación. Nódulos pulmonares menores a 4 mm, algunos calcificados de aspecto benigno. Superficies pleurales y pericardio sin alteraciones. Corazón de tamaño normal. Grandes vasos mediastínicos de calibre y trayecto conservado. No se observan linfonodos hiliares ni mediastínicos mayores a 10 mm. Esqueleto torácico sin lesiones destructivas. Tiroides algo aumentada de tamaño con realce heterogéneo.

IMPRESIÓN:
Bocio leve.